TC de tórax

Hallazgos:
Aorta torácica de calibre y trayecto conservados en todos sus segmentos. Presenta engrosamiento y aumento de densidad espontanea de su pared, la que se extiende desde su porción ascendente hasta la porción suprarrenal de la aorta abdominal, asociado a discreto realce parietal subadventicial de los segmentos mencionados en fase tardia. No se observan flaps de disección ni dilataciones aneurismáticas. Placas ateromatosas calcificadas parietales aisladas del cayado y aorta descendente. Troncos supraaorticos de calibre normal en los segmentos visibles. Origen común del tronco braquiocefálico y arteria carótida común izquierda. Tronco de la arteria pulmonar de 25 mm. de diámetro. No se observan defectos de llene evidentes de la arteria pulmonar y sus ramas. Corazón de tamaño normal. Ateromatosis coronaria. Leve derrame pericardico de 7 mm de espesor a nivel de ápex. Linfonodos mediastínicos de tamaño normal. Algunos linfonodos calcificados hiliares derechos. Árbol traqueo-bronquial principal permeable. Opacidades reticulares periféricas bilaterales de predominio en las áreas de declive, asociado a discreto vidrio esmerilado, que pudieran estar en contexto de hipoinsuflación. No se observan imágenes de condensación ni nódulos de aspecto sospechoso. No se observa derrame pleural. Secuelas de fracturas costales derechas y de la 3ª costilla izquierda. Cambios degenerativos de la columna dorsal. Lesiones de aspecto quístico hepática y renales bilaterales. Dilatación de la vía biliar extrahepática de hasta 12 mm, que se afina hacia distal.

Impresión diagnóstica:
Hallazgos compatible con extenso hematoma intramural de la aorta torácica ascendente, cayado, y descendente, así como aparente de la aorta abdominal suprarrenal. Leve derrame pericardico. Ateromatosis calcificada aortocoronaria. Lesiones de aspecto quístico hepática y renales bilaterales. Dilatación de la vía biliar extrehepática.